Informe de TC de tórax

Descripción de hallazgos:
Aorta torácica de calibre y trayecto conservados. No se observan flaps de disección, dilatación aneurismática ni imágenes de hematomas intramurales. Presenta placas ateromatosas predominantemente hipodensas con finas calcificaciones, con mayor compromiso de la aorta ascendente y descendente, sin estenosis ni signos de ulceración significativa. Medidas aproximadas de la aorta torácica: Aorta ascendente (máximo) 36 mm. Arco aórtico 28 mm de Aorta descendente proximal 29 mm, tercio medio 28 mm. Aorta a nivel de unión toracoabdominal 26 mm. Vasos supraaórticos de origen habitual y calibre normal, permeables. Troncos coronarios de origen normal. Calcificaciones en vasos coronarios. Tronco de la arteria pulmonar mide 25 mm. Corazón de tamaño normal. Superficies pleurales y pericardio sin alteraciones. No se observa derrame pleural. Árbol traqueobronquial principal permeable. No se observan focos de condensación. Nódulo calcificado, bandas retractiles y pequeña bronquiolectasia en ápice derecho , de aspecto cicatricial. Nódulo calcificado basal izquierdo, benigno. Nódulo subpleural de 6 mm en el segmento lateral del lóbulo medio (imagen 205). Nódulo sólido poligonal de 5 mm en el segmento basal lateral del lóbulo inferior izquierdo, probablemente linfonodo intrapulmonar. Quistes subpleurales biapicales de hasta 15 mm a derecha. Atelectasias subsegmentarias en língula y los segmentos basales posteriores de lóbulos inferiores. No se observan adenopatías mediastínicas. Linfonodos calcificados subcarinales e hiliares izquierdos Cambios degenerativos de la columna dorsal. Fractura del arco anterior de la cuarta costilla izquierda y posiblemente de la quinta, de aspecto reciente y con signos de consolidación incipiente.

Impresión:
Examen sin evidencia de síndrome aórtico agudo. Ateromatosis aórtica y coronaria Nódulo pulmonar derecho, inespecífico. Fracturas costales izquierdas de aspecto reciente.